Tomografía computada de tórax

Hallazgos:
Vía aérea principal permeable. No se observa focos de condensación. Fenómenos atelectásicos en los lóbulos inferiores. Persisten pequeños nódulos de hasta 3 mm en el lóbulo superior derecho y segmento basal lateral del lóbulo inferior izquierdo, sin variaciones. Ascenso del hemidiafragma derecho. No se observa derrame pleural. Grandes vasos mediastínicos de calibre y trayecto normales. Corazón de tamaño normal. Linfonodos mediastínicos de tamaño normal.

Impresión:
Pequeños nódulos pulmonares bilaterales, estables en tamaño, de aspecto benigno.